Hallazgos:
Tráquea y bronquios principales permeables. Estructuras vasculares mediastínicas de trayecto y calibre normales. Ateromatosis cálcica aórtica. Corazón tamaño normal. Pericardio fino. Calcificaciones en territorio de arterias coronarias. Calcificaciones en el plano de la válvula aórtica. Nódulo de 2 mm en el lóbulo inferior derecho sin cambios (imagen 210). Nódulo de 3 mm en el segmento basal posterior del LID (imagen 256), sin cambios. El nódulo lobulado del segmento basal lateral del lóbulo inferior derecho ha disminuido de tamaño , mide 5 mm (medía 8 mm) (imagen 229). No han aparecido otras lesiones nodulares.

Impresión diagnóstica:
Control de nódulos pulmonares, dos de ellos estables y uno con franca disminución de su tamaño Ateromatosis aórtica y coronaria. Calcificación del plano valvular aórtico